Hallazgos:
Examen técnicamente adecuado, con buena opacificación de la arteria pulmonar y sus ramas. No se observan defectos de llene en el árbol arterial pulmonar compatibles con trombos. Tronco de la arteria pulmonar de 34 mm de diámetro. Cardiomegalia a expensas de crecimiento biauricular. Relación VD/VI menor a 1. Calcificaciones en el plano valvular mitral. Placas de ateroma hipodensas y calcificadas aortocoronaria y vasos supraaórticos. En el cayado de la aorta y aorta descendente, se observa irregularidad parietal con algunas imágenes sugerentes de úlceras penetrantes, no asociados a hematoma. No se observan linfonodos mediastínicos aumentado de tamaño. No se reconoce derrame pleural ni pericárdico. Árbol traqueo-bronquial principal permeable. Engrosamiento pleuroparenquimatoso bilateral mayor en ambas regiones apicales. Patrón reticular subpleural bilateral difuso, asociado a algunas bronquiectasias por tracción, sin panal. No se observan imágenes de condensación categóricas y nódulos pulmonares de aspecto sospechoso. Aplastamiento del cuerpo vertebral de T9, sin retropulsión del muro posterior. Depresión de las plataformas inferior y superior de los cuerpos vertebrales de T4 y L2 respectivamente.

Impresión:
Examen sin evidencia de tromboembolismo pulmonar Dilatación del tronco de la arteria pulmonar, sugerente de hipertensión pulmonar. Cardiomegalia a expensas de crecimiento biauricular. Ateromatosis aortoilíaca y de vasos supraaórticos, con algunas imágenes de úlceras penetrantes del arco y aorta descendente, no asociado a hematoma. Hallazgos concordantes con enfermedad pulmonar difusa con elementos de fibrosis, sin panal. Aplastamiento del cuerpo vertebral de T9 y depresión de las plataformas vertebrales de T4 y L2, según lo descrito.